TOMOGRAFÍA COMPUTADA DE TÓRAX
HALLAZGOS: Tráquea y bronquios permeables, de calibre conservado. No se observan focos de condensación ni nódulos mayores de 3 mm. Superficies pleurales normales, sin derrame. Grandes vasos del mediastino de trayecto y calibre conservado. Placas de ateroma calcificadas en la pared aórtica que se distribuyen principalmente en el cayado y aorta descendente. En la aorta ascendente se observan placas de calcio en la región posterior y superior, escasas. Algunas placas de calcio en la raíz aórtica. Extensas calcificaciones en arterias coronarias en los tres territorios. Corazón de tamaño normal. No se observan linfonodos hiliares o mediastínicos aumentados de tamaño. No se identifican lesiones óseas.
IMPRESIÓN: Aterosclerosis aórtica y coronaria según lo descrito.